TC de tórax

Hallazgos:
Tráquea y bronquios fuentes permeables. Escasos infiltrados en vidrio esmerilado periféricos en el lóbulo superior derecho. Leve retículo intralobulillar asociado a septos engrosados, bronquielectasias por tracción y escaso vidrio esmerilado periféricos, de predominio en los segmentos basales del lóbulo inferior izquierdo. Atelectasia de los segmentos basales del lóbulo inferior derecho con ascenso del hemidiafragma derecho. No se identifica nódulos pulmonares sospechosos. Leve derrame pleural bilateral mayor a derecha. Corazón de tamaño normal. Leve derrame pericárdico. La arteria pulmonar mide 30 mm. Aorta de calibre normal. Leve ateromatosis cálcica aórtica. Linfonodos mediastínicos de tamaño normal. Disminución de altura del muro anterior del cuerpo L1, sugerente de fractura por aplastamiento.

Impresión:
Enfermedad pulmonar intersticial leve, asociada a fenómenos congestivos leves en base izquierda. Leve derrame pleural y pericárdico. Leve ateromatosis cálcica aórtica. Ascenso del hemidiafragma derecho con atelectasia lobar inferior derecha. Fractura por aplastamiento del cuerpo L1.